TC de tórax
Descripción de hallazgos: Artefacto de movimiento respiratorio. Vía aérea principal permeable, con tubo traqueal a 25 mm de la carina. Secreciones traqueales. Similar extensión de la ocupación bilateral difusa del espacio aéreo, pero que ha evolucionado a extensos focos de condensación y engrosamiento septal predominantemente en los lóbulos superiores y medio, persistiendo compromiso mayor del 70% del parénquima pulmonar. También se aprecia aparición de extensos focos de condensación - atelectasia en los lóbulos inferiores y mayor extensión de estos en la língula, mientras que en el lóbulo medio no evidencian variaciones significativas. Derrame pleural laminar bilateral, algo mayor a izquierda. Corazón de tamaño normal. No se observa derrame pericárdico. Leve dilatación del tronco de la arteria pulmonar, mide 30 mm (antes 26 mm). Aorta y vasos supraaórticos permeables y de calibre normal, con ateromatosis. Mayor tamaño de linfonodos mediastínicos, hasta 10 mm. No se observa aparición de lesiones óseas de aspecto agresivo. Tiroides aumentada de tamaño. Catéter central periférico izquierdo con extremo distal en vena cava superior, sin cambios. Sonda gástrica con extremo distal en el cuerpo.
Impresión: Extensa neumonía multifocal, con evolución del vidrio esmerilado a condensaciones, según lo descrito. Derrame pleural laminar bilateral. Bocio difuso. Resto del estudio sin cambios.